TC de tórax
Hallazgos: Raíz aórtica de morfología tricúspide. El diámetro en segmento sinusal en de 37 mm. La aorta ascendente mide 24 mm. El arco aórtico transverso mide 26 mm, la aorta descendente mide 25 mm, no presenta dilataciones aneurismáticas. Existe ateroma leve caracterizado por placas parcialmente calcificada. Troncos supraaórticos con secuencia origen convencional, permeables. Arterias coronarias de origen convencional, dominancia derecha, ectasia proximal de la DA y coronaria derecha, no hay lesiones obstructivas proximales de los vasos coronarios. Calcificación leve de la válvula mitral. No hay linfoadenopatías mediastínicas ni hiliar. Vía aérea central permeable, pulmones adecuadamente insuflados, presentando leve enfisema.
Impresión: Aorta torácica de calibres normales. Ateromatosis leve de la aorta torácica. Leve enfisema pulmonar.